TC de tórax
Descripción de hallazgos: Disminución significativa de la colección pectoral derecha en relación a un tubo de drenaje a este nivel. Disminución de tamaño de la colecciones de la pared torácica en relación a los focos de fractura costal. Disminución del derrame pleural derecho. Tubo de drenaje pleural en el plano de la cisura menor. Extensa condensación pulmonar derecha que compromete el lóbulo inferior y parte del lóbulo medio y el lóbulo superior con áreas hipodensas en su interior. Disminución del derrame pleural izquierdo. Corazón y grandes vasos sin variación. Vía venosa en vena cava superior.